TC de tórax

Hallazgos:
Examen técnicamente adecuado, con buena opacificación de la arteria pulmonar y sus ramas. No se observan defectos de llene en el árbol arterial pulmonar compatibles con trombos. Tronco de la arteria pulmonar de 25 mm de diámetro. Cámaras cardiacas de tamaño conservado, con relación VD/VI < 1. Grandes vasos mediastínicos sin alteraciones. Moderado compromiso ateromatoso parcialmente calcificado de la aorta torácica, sus ramas coronarias y troncos supraaorticos, con placas irregulares y ulceradas a nivel de cayado y aorta descendente, sin cambios significativos. No se observan linfonodos mediastínicos aumentados de tamaño. Superficies pleurales y pericardio sin alteraciones. Extenso enfisema centrolobulillar y paraseptal bilateral, mayor hacia los lóbulos superiores, sin cambios significativos respecto a estudio previo. Atelectasia del segmento lateral del lóbulo medio. Algunos pequeños focos de retículo y vidrio esmerilado bibasales. Se identifica un nódulo sólido en el segmento basal lateral del lóbulo inferior izquierdo de base pleural de 5 mm, que tenía densidad en vidrio esmerilado en estudio de septiembre del 2015, sin cambios de tamaño respecto a estudio previo. No se observan otros nódulos mayores de 4 mm de aspecto sospechoso. No se observa derrame pleural ni pericárdico Esqueleto torácico sin lesiones. Signos de espondilosis dorsal. Incidentalmente se identifica un quiste hepático que mide 18 mm y uno renal derecho que mide 11 mm.

Impresión diagnóstica:
Examen sin evidencias de tromboembolismo pulmonar. Atelectasia parcial del lóbulo medio. Extenso enfisema paraseptal y centrolobulillar. Nódulo pulmonar en LII de naturaleza indeterminada. Ateromatosis aortocoronaria con placas irregulares y ulceradas en cayado y aorta descendente. Quistes hepático y renal derecho.